INFORME DE TC DE TÓRAX

Antecedentes clínicos de tromboembolismo pulmonar. Control. Se dispone tomografía computada previa del 17 de agosto del 2017 para comparar. Hallazgos. Importante disminución del extenso tromboembolismo pulmonar bilateral respecto del estudio previo, con significativa recanalización de trombos agudos visibles en estudio previo. Se identifica trombo lineal de aspecto crónico en arteria pulmonar para el LID, interlobar ipsilateral, y arteria para la língula y segmentos basales del LII. El tronco de arteria pulmonar aumentada de calibre, mide 32 mm. La relación arteria pulmonar y aorta superior de 1. No se identifica dilatación de las arterias bronquiales. No se ha agregado mosaico de perfusión ni áreas de condensación pulmonar. No hay evidencias de derrame pleural. Corazón de tamaño normal. En el arco aórtico derecho y arteria subclavia izquierda aberrante como variante de la normalidad, sin cambios. Leve dilatación diverticular en la base, sin variación. Vena cava superior permeables. No se han agregado adenopatías. Pared torácica sin lesiones.

IMPRESIÓN:
Control tromboembolismo pulmonar. Trombos periféricos de aspecto crónico bilaterales. Dilatación de la arteria pulmonar.